HALLAZGOS:
Árbol traqueo-bronquial principal permeable. Pulmones sin imágenes de condensación. Áreas reticulares subpleurales y leve engrosamiento pleural en lóbulos superiores. Persiste el nódulo de 4 mm en el segmento basal posterior del LID (imagen 167), sin cambios. Superficies pleurales y pericardio sin alteraciones. Corazón de tamaño normal. Grandes vasos mediastínicos de calibre y trayecto normales. No se observa linfonodos mediastínicas aumentadas de tamaño. No se identifica adenopatías axilares. Esqueleto torácico sin lesiones óseas traumáticas ni destructivas. Foco de enostosis en cuerpo vertebral de T11, sin cambios. Clips metálicos mamarios.

IMPRESIÓN:
Nódulo pulmonar derecho, sin variaciones respecto a estudio previo. Cambios fibrosos pleuropulmonares en lóbulos superiores, estables.